Hallazgos:
Árbol tráqueo-bronquial principal permeable, con escasas secreciones móviles en la tráquea. Patrón pulmonar intersticial fibroso, reticular, de predominio subpleural, con gradiente ápico basal, con bronquiectasias y bronquiolectasias por tracción y panalización de predominio basal. Nódulo pulmonar sólido subpleural, rodeado de retículo, de aproximadamente 15 mm en la língula (imagen 51). No se observa derrame pleural. Pericardio sin alteraciones. Corazón de tamaño normal. Grandes vasos mediastínicos de trayecto y calibre normal. Aorta y troncos supraaórticos con calcificaciones parietales. Se observa linfonodos mediastínicos levemente aumentados de tamaño, algunos de ellos calcificados, prevertebrales de hasta 7mm, paratraqueales superiores e inferiores derechos de hasta 9mm, preaórticos de hasta 5mm, subaórticos de hasta 8mm y subcarinales de hasta 9 mm. No se observan lesiones óseas torácicas traumáticas ni infiltrativas. Hernia hiatal por deslizamiento.

Impresión:
Enfermedad pulmonar difusa fibrosa con patrón de neumonia intersticial usual. Nódulo sólido izquierdo de aspecto indeterminado. Hernia hiatal.